Informe de TC de tórax

Descripción de hallazgos:
La pequeña zona en vidrio esmerilado mal delimitada del segmento apicoposterior de lóbulo superior izquierdo no ha aumentado de tamaño. En su extremo superior, sin embargo, se ha hecho más evidente una banda densa de 5 x 2 mm, que se puede considerar componente sólido. El nódulo parcialmente calcificado en el lóbulo inferior izquierdo (imagen 222) y el nodulo lingular en vidrio esmerilado de 5 mm (imagen 113), no Tráquea y bronquios principales permeables. Ateromatosis cálcica en el arco aórtico y arteria coronaria. Corazón de tamaño normal. Pericardio fino. No se observa linfonodos mediastínicos aumentados de tamaño. Persiste contorno nodular en el polo inferior del lóbulo tiroideo derecho

Impresión:
Aparición de componente sólido en el nódulo en vidrio esmerilado del lóbulo superior izquierdo. Considerarlo lesión sospechosa. Los restantes nódulos se observan estables en tamaño forma. Probable nódulo tiroideo derecho.